Tomografía computada de tórax

Hallazgos:
Extensa ateromatosis aórtica torácica, con placas ulceradas y otras calcificadas en aorta ascendente y arco aórtico y aorta descendente. Calcificaciones en el plano valvular aortico. No se observa signos inflamatorios perivasculares. Aneurisma sacular de la pared derecha de aorta descendente de 12 mm de longitud cuello de 12 mm. Sin cambios. Ateromatosis cálcica de ambas carótidas, subclavias y coronarias. Disminución del diámetro transverso de la tráquea de hasta 7mm, configurando una tráquea “en sable”. Árbol tráqueo-bronquial principal permeable, con secreciones mucosas en bronquios principales. Severo enfisema centrolobulillar y paraseptal difuso. No se observa imágenes de condensación. Nódulo de 7 mm con retracción del parénquima adyacente en el lóbulo inferior izquierdo, sin cambios (imagen 158). No se observa otros nódulos sospechosos. Pleura sin alteraciones. Corazón de tamaño normal. Pericardio sin alteraciones. Resto de grandes vasos mediastínicos de trayecto y calibre normal. No se observa linfonodos mediastínicos aumentados de tamaño. No se observa lesiones óseas infiltrativas. Anillo valvular aórtico: 28 mm Porción sinusal 41 mm Unión sino-tubular 29 mm Aorta ascendente proximal 35 mm Arco aórtico transverso 28 mm Istmo 27 mm Aorta descendente proximal: 39 mm Aorta descendente tercio medio: 27 mm Aorta descendente distal: 24 mm

Impresión:
Aneurisma sacular de aorta descendente proximal, sin cambios. Extensa ateromatosis aórtica, con placas ulceradas en arco aórtico Ateromatosis de arterias coronarias y vasos supraaórticos. Esclerosis calcificada de la valvula aórtica. Enfisema pulmonar severo. Nódulo pulmonar en el LII, sin cambios.